Tomografía computada de tórax

Descripción de hallazgos:
Vía aérea principal permeable. Moderado enfisema pulmonar paraseptal y centrolobulillar. No se observa focos de condensación ni nódulos mayores de 5 mm. Finas imágenes lineales basales subpleurales, inespecíficas. Grandes vasos del mediastino permeables y de calibre normal. Escasas placas de ateroma parcialmente calcificadas aórticas y en el origen de los troncos supraaórticos. Corazón de tamaño normal, sin derrame pericárdico. No se observa adenopatías. Algunas secuelas traumáticas costales derechas. No se observa lesiones óseas infiltrativas.

Impresión:
Sin evidencias de diseminación secundaria. Moderado enfisema pulmonar. Ateromatosis aórtica.